Tomografía computada de tórax
Hallazgos: Examen técnicamente adecuado, con buena opacificación de la arteria pulmonar y sus ramas. No se observan defectos de llene en el árbol arterial pulmonar compatibles con trombos. Tronco de la arteria pulmonar de 23 mm de diámetro. Cámaras cardiacas de tamaño conservado, con relación VD/VI < 1. Grandes vasos mediastínicos de trayecto y calibre normales. Placas ateromatosas aorto-coronarias. No se observan linfonodos mediastínicos aumentados de tamaño. Superficies pleurales y pericardio sin alteraciones. Árbol traqueo-bronquial principal permeable. Pulmones adecuadamente insuflados, sin imágenes de condensación, con pequeñas bandas atelectásicas basales izquierdas y escaso retículo bibasal, asociado a la presencia de una linea subpleural irregular basal posterior, que podrían traducir la presencia de fibrosis en estado inicial. Mínimo enfisema centrolobulillar, Tenues opacidades mal definidas con densidad en vidrio esmerilado en segmento apical y basal medial derechos, de aspecto inespecífico. Nódulo sólido de 5mm en segmento anterior del LSD Opacidad nodular fusiforme intracisural izquierda de aproximadamente 16mm, que pusiera corresponder a pequeño derrame intracisural residual.
Impresión: Examen sin evidencias de tromboembolismo pulmonar. Nódulos pulmonares de naturaleza indeterminada. Ateromatosis aorto-coronaria.